Informe de TC de tórax
Hallazgos: Adecuada opacificación de la arteria pulmonar y sus ramas principales, identificando un pequeño defecto de llene en una rama subsegmentaria basal posterior izquierda. No identifico otros defectos de llene en el árbol arterial pulmonar. Tronco de la arteria pulmonar de calibre normal, mide 22 mm. Aorta torácica de calibre normal. Corazón de tamaño normal, sin signos de sobrecarga ventricular derecha. Vía aérea central principal permeable. No identifico focos de condensación ni de opacidades en vidrio esmerilado. No se aprecian nódulos pulmonares sospechosos. Pequeños nódulos sólidos de morfología poligonal en pulmón derecho de hasta 5mm, que impresionan corresponder a linfonodos intrapulmonares. Pericardio y superficies pleurales sin alteraciones. Linfonodos mediastínicos menores de 10 mm Esqueleto torácico sin lesiones agresivas evidentes. Nódulo tiroideo derecho de 6 mm. Vía venosa yugular derecha con extremo distal en aurícula derecha.
Impresión diagnóstica: Tromboembolismo pulmonar de una rama subsegmentaria basal posterior izquierda, de la baja carga embólica y sin signos de sobrecarga ventricular derecha. Examen sin hallazgos sugerentes de neumonía viral. Nódulo tiroideo derecho.